INFORME DE TC DE TÓRAX

DESCRIPCIÓN DE HALLAZGOS:
El nódulo del lóbulo superior derecho y lóbulo inferior derecho, ambos menores de 4 mm de diámetro, no presentan variaciones con respecto a tomografías previas. Nódulo calcificado menor de 2 mm de diámetro en el segmento basal lateral del lóbulo inferior izquierdo, sin variaciones. No han aparecido nuevos nódulos pulmonares. No se observa derrame pleural. El árbol traqueobronquial principal permeable. No se observa linfonodos mediastínicos aumentados de tamaño. Placas calcificadas en aorta y arterias coronarias. Cámaras cardíacas de tamaño normal.

IMPRESIÓN:
Pequeños nódulos pulmonares de aspecto benigno (estables en tamaño en tres años de control).